Informe de TC de tórax

Hallazgos:
Árbol traqueo-bronquial principal permeable. Atelectasia compresiva de segmento ligular y de segmentos basales del lóbulo inferior izquierdo, de leve menor cuantía que estudio previo. La masa mediastínica superior y anterior mide actualmente 12 x 10 x 13 mm en sus diámetros transverso, anteroposterior y longitudinal (15 x 12 x 17 mm previamente), no presenta signos de invasión de la pared costal y presenta leve compresión del tronco de la arteria pulmonar y la vena braquiocefálica izquierda sin signos de invasión vascular. Actualmente en su mayoría presenta estructura quística. Derrame pleural laminar izquierdo significativamente menor que en examen previo. Leve derrame pericárdico, también de menor cuantía. Corazón de tamaño normal. Linfonodo prevascular de 10 mm. Esqueleto torácico sin lesiones traumáticas ni infiltrativas evidentes. Reservorio de quimioterapia con extremo distal en vena cava superior.

Impresión:
Tumor mediastínico conocido que presenta menor tamaño respecto a estudio previo. Derrame pleural izquierdo laminar y pericárdico leve.